Informe de TC de tórax

Hallazgos:
Tubo traqueal con extremo distal insinuado en el bronquiofuente derecho. Bronquios principales permeables. Compromiso pulmonar difuso caracterizado por opacidades parchadas de relleno alveolar, aumento de la densidad en vidrio esmerilado, algunos engrosamientos septales. Derrame plueral bilateral de moderada cuantía, sin nódulos ni áreas de encapsulamiento. Aorta torácica de calibre normal. Arteria pulmonar de calibre conservado. El tronco de la arteria pulmonar levemente aumentado de calibre a 3 cm, no se observa defectos de llene. Corazón aumentado de tamaño en forma global. Vía venosa izquierda con extremo distal en vena cava superior. Sonda enteral por esófago torácico con extremo dirigido hacia abdomen. Várices esofágicas en torno al esófago en el tercio distal. Hay un aumento difuso de la densidad del tejido adiposo subcutáneo y mediastínico y una colección líquida laminar del plano facial en la región infra escapular izquierda.

Impresión diagnóstica:
Compromiso pulmonar difuso cuyo patrón sugiere neumonía multifocal, asociado a algún grado de edema. Intubación monobronquial derecha en la posición del examen. Edema generalizado. Derrame pleural bilateral. Várices esofágicas.